TOMOGRAFÍA COMPUTADA DE TÓRAX

HALLAZGOS:
Aorta ascendente de trayecto y calibre normales, diámetro de 37 mm sin cambios. Endoprótesis del arco aórtico y aorta descendente indemne, permeable y sin cambios de posición. No han aparecido filtraciones periprotésicas. El extremo proximal muestra un sello adecuado no midiendo el origen de la arteria subclavia izquierda. Puente carótideo- subclavio izquierdo permeable, con adecuado flujo distal. El sello distal presenta aposición incompleta a la pared, con leve flujo periprotésico, que no muestra cambios. El diámetro máximo de la aorta torácica se observa a este nivel, donde alcanza los 45 mm y tampoco ha variado. Flap de disección residual distal a la prótesis, con ambos lúmenes permeables y algunos sitios de entrara y re-entrada en aorta torácica, sin cambios. No se observa dilatación significativa de los restantes segmentos de la aorta torácica al comparar con estudio previo. Tronco pulmonar de calibre normal. Corazón de tamaño normal. Ateromatosis coronaria y de vasos supraaórticos. Tráquea y bronquios permeables. Parénquima pulmonar sin focos de condensación ni nódulos sospechosos. Banda parenquimatosa basal medial izquierda, de aspecto cicatricial. Superficies pleurales normales.

IMPRESIÓN:
Control de disección aórtica tipo Standford B tratada con endoprótesis en arco aórtico y aorta descendente proximal, sin complicaciones ni variaciones respecto a estudio previo. Puente carótido subclavio izquierdo permeable. Ateromatosis coronaria y de vasos supraaórticos.